Hallazgos: Parénquima pulmonar de volumen y arquitectura conservados. No observo foco de condensación ni signos de enfermedad pulmonar intersticial. Corazón y vasos mediastínicos de calibre y configuración normal, calcificación ateromatosa aórtica y coronaria, moderada. No hay adenopatías o masas mediastínicas. No hay derrame, ni engrosamiento de la pleura, o el pericardio. En el arco anterior de la quinta costilla izquierda se aprecia una fractura no desplazada parcialmente consolidada.
Impresión diagnóstica: Ateromatosis aortocoronaria. Fractura costal izquierda.